TC de tórax

Hallazgos:
Prótesis aórtica que se extiende desde cefalico a nivel de la la emergencia de la arteria braquiocefálica izquierda hasta la aorta abdominal, previo a la emergencia del tronco celíaco, a este nivel se identifica acintada la protesis en el lumen real, el lumen falso permeable hasta t11 en nivel cefalico . Trombosis con calcificaciones endoluminales periprotésicos. Imagen sugerente de endoleak tipo II cefalico a nivel de una rama toracica alta. Exite permeabilidad del stent, con estenosis distal producto de la diseccion a nivel distal. Vasos supraaorticos permeables. Aorta torácica mide 63 mm en su origen transverso, Dilatación del tronco de la arteria pulmonar, mide 38 mm en su diámetro mayor. Corazón de tamaño normal. No se observa derrame pericárdico. Ateromatosis cálcica de las arterias coronarias. Linfonodos mediastínicos de tamaño normal. No se observa derrame pleural Árbol traqueo-bronquial principal permeable. Pulmones adecuadamente insuflados, sin imágenes de condensación ni nódulos. Esqueleto torácico sin lesiones.

Impresión:
Prótesis aórtica toracica tratando diseccion evidenciando permeabilidad del lumen falso de caudal a cefalico ,t11,por sobre el nivel de la protesis, L1,. Imagen sugerente de endoleak tipo II cefalico a nivel de una rama toracica alta. Ateromatosis cálcica aórtica y de las arterias coronarias. Dilatación del tronco de la arteria pulmonar.